Hallazgos: Tráquea y bronquios principales permeables. Leve diltación bronquial en segmento anterior del lóbulo superior derecho y segmento posterior del lóbulo inferior de este mismo lado. También se observan dilataciones bronquiales en relación a un área de aspecto cicatricial en el lóbulo superior, con una gruesa calcificación, que estaba presente en el examen anterior y no presenta cambios y se asocia a disminución del volumen pulmonar. En el segmento lingular superior se observan algunas imágenes nodulares y en anillo que estaban presentes también en el examen previo y impresionan corresponder a bronquios de pared engrosada e impactación mucosa de la vía aérea distal. En este examen se han agregado pequeñas opacidades nodulares, con morfología de árbol en brote en el segmento posterior del lóbulo inferior izquierdo, que sugieren cambios inflamatorios de la vía aérea distal. Granulomas calcificados bilaterales. Enfisema centrolobulillar de predominio en las regiones superiores de ambos pulmones. Pequeña bula apical izquierda de 11 mm. En el mediastino persisten los linfonodos aumentados de tamaño visible en examen anterior que no presentan variaciones. Ateromatosis aórtica. Corazón de tamaño normal. Calcificaciones en el anillo valvular mitral. Circulación colateral en la pared torácica.
Impresión diagnóstica: Lesiones cicatriciales en ambos pulmones y granulomas calcificados, sin cambios al comparar con estudio anterior. Las opacidades pulmonares visualizadas en el segmento posterior del lóbulo inferior izquierdo pueden corresponder a cambios inflamatorios de la vía aérea distal. Enfisema pulmonar. Adenopatías mediastínicas sin cambios. Circulación colateral que según estudio anterior es dado por una trombosis de la vena cava superior. No se observan signos de hemorragia pulmonar.